TC de tórax

Hallazgos:
Aorta torácica de calibre y trayecto conservados en todos sus segmentos. Extensa ateromatosis Tronco de la arteria pulmonar de 31 mm de diámetro. Corazón de tamaño normal. Ateromatosis coronaria. Adenopatía subcarinal de 10 mm. Superficies pleurales y pericardio sin alteraciones. Árbol traqueo-bronquial principal permeable. Atelectasias subsegmentarias y retículo subpleural en áreas de declive de ambos lóbulos inferiores. No se identifican imágenes de condensación ni nódulos sospechoso. Extensos cambios degenerativos en columna vertebral, con acuñamientos anteriores de los cuerpos vertebrales T6 y T12.

Impresión diagnóstica:
Ateromatosis aortocoronaria. Aumento del diámetro en arteria pulmonar, como probable signo de hipertensión pulmonar. Adenopatía mediastínica, inespecífica.